Informe de TC de tórax

Hallazgos:
Árbol traqueo-bronquial principal permeable. No se identifica condensación ni nódulos. Leve derrame pleural bilateral, mayor a derecha. Corazón de tamaño normal. Pericardio sin alteraciones. Grandes vasos mediastínicos de trayecto y calibre normales. No se observan linfonodos mediastínicos aumentados de tamaño. Tiroides difusamente aumentada de tamaño, heterogénea, sin nódulos en sus segmento visible. Vía venosa yugular derecha con su extremo insinuado en aurícula derecha. Esqueleto torácico sin lesiones.

Impresión diagnóstica:
Leve derrame pleural bilateral, mayor a derecha. Bocio.